TC de tórax

Hallazgos:
Árbol tráqueo-bronquial principal permeable. Arteria pulmonar, sus ramas principales y segmentarias permeables sin signos de TEP Aorta permeable y de calibre conservado. Como variante anatómica se identifica subclavia derecha aberrante. Campos pulmonares con imagen de condensación en segmento basal posterior derecho asociado a derrame pleural laminar. Atelectasia segmentaria en la base izquierda. No se observa linfonodos mediastínicos aumentados de tamaño. Corazón de tamaño normal. Incidentalmente se observa mínimo neumoperitoneo probablemente residual (antecedente quirúrgico) y leve cantidad de liquido libre perihepatico

Impresión diagnóstica:
Examen negativa para TEP Condensación basal derecha con mínimo derrame pleural asociado.